Tomografía computada de tórax
Descripción de hallazgos: Árbol traqueo bronquial principal permeable. Enfisema centrolobulillar y paraseptal difuso, moderado. Persisten sin cambios significativos los nódulos pulmonares localizados en: - Segmento apical del lóbulo superior derecho, de 4 mm (imagen 44). - Segmento superior del lóbulo inferior izquierdo, paracisural, de 4.5 mm (imagen 45) - Segmento lateral del lóbulo medio, subpleural, de 4 mm (Imagen 112). No han aparecido nuevos nódulos pulmonares. No se observa focos de condensación. Superficies pleurales y pericardio sin alteraciones. Corazón de tamaño normal. Grandes vasos mediastinicos de trayecto y calibre normal. Ateromatosis aórtica. Linfonodos paratraqueales bilaterales prominentes, de hasta 8 mm en su eje menor, sin cambios. Linfonodos hiliares derechos prominentes, hasta 10 mm en su eje menor, sin cambios. Estructura ósea con cambios degenerativos e imágenes escleróticas de cuerpos vertebrales que tan visible previamente.
Impresión: Examen sin cambios significativos respecto a estudios previos.